TOMOGRAFÍA COMPUTADA DE TÓRAX

HALLAZGOS:
Tubo de traqueostomía bien posicionado. Arbol traqueobronquial principal permeable. Se observa neumotórax derecho moderado a severo con desplazamiento de estructuras mediastínicas hacia izquierda. Presenta pequeño foco de atenuación en vidrio esmerilado en el segmento anterior del lóbulo superior derecho. Condensación del segmento medial y lateral del lóbulo inferior derecho. La superficie de estos segmentos se observa adherida a la pleura parietal. No se observa derrame pleural. Sonda nasoenteral en esófago con extremo distal hacia estómago. Aorta con múltiples calcificaciones parietales al igual que algunas arterias coronarias. Se observa una adenopatía de 15 mm de diámetro paratraqueal superior derecha. Corazón de tamaño normal. No observo derrame pericárdico.

IMPRESIÓN:
Neumotórax derecho de gran cuantía.. Foco de condensación de segmentos posteriores del lóbulo inferior derecho